TC de tórax

Hallazgos:
Árbol tráqueo-bronquial principal permeable. Tubo traqueal a 2 cm de la carina Aorta de calibre normal. Se observa arco aórtico a derecha, con origen de la arteria subclavia izquierda desde el segmento proximal de la aorta descendente. Tronco de la arteria pulmonar de calibre aumentado, mide 36 mm. Foco de condensación en ambos lóbulos inferiores de mayor extensión a estudio previo. También se observa mayor número y tamaño de los nódulos, destacando los del LSI que miden hasta 12 mm y presentan signos de cavitación. No se observa derrame pleural. Adenopatías en región paratraqueal inferior derecha y paratraqueal superior izquierda de hasta 18 mm. Corazón de tamaño normal.

Impresión diagnóstica:
Focos de condensación y nódulos, algunos cavitados, de aspecto infeccioso-embólico. Se observa mayor extensión respecto a estudio previo. Aumento del calibre de la arteria pulmonar lo que puede estar en el contexto de hipertensión pulmonar. Como variante anatómica arco aórtico derecho.